INFORME DE TC DE TÓRAX

HALLAZGOS:
Vía aérea central permeable, con tubo traqueal a 21 mm de la carina. Secreciones traqueales y bronquios principales. Leve engrosamiento de las paredes bronquiales. Atelectasias bibasales. Engrosamientos pleuroparenquimatosos lineales, de aspecto cicatricial en lóbulos superiores. No se observa focos de condensación ni nódulos sospechosos. Superficies pleurales sin alteraciones. Compromiso inflamatorio de todos los compartimentos mediastínicos, caracterizado por aumento de densidad del tejido adiposo, sin colecciones delimitadas ni neumomediastino, destacando un bolsillo de contenido líquido paracardiaca posterior derecha, que mide aproximadamente 41 x 18 mm, por detrás de la vena pulmonar inferior derecha. Adenopatía infracarinal de 10 mm e hiliares de hasta 9 mm. Corazón de tamaño normal. Calcificaciones en arterias coronarias y plano valvular aórtico. Calcificación del anillo mitral. Grandes vasos mediastínicos de trayecto y calibre normales. Ateromatosis cálcica del arco aórtico y troncos supraaórticos. Disminución de calibre difuso de las arterias carótidas comunes y de la vena braquiocefálica izquierda en relación a cambios inflamatorios de las partes blandas cervicales inferiores. Tiroides de tamaño normal, con nódulo de 9 mm en el lóbulo izquierdo. En las porciones visibles del abdomen destaca áreas parcheadas de disminución de captación del contraste del parénquima renal izquierdo asociado a aumento de atenuación del tejido adiposo perirrenal y de la primera porción del sistema excretor, leve engrosamiento de la fascia pararrenal posterior izquierda. Vesícula distendida, de pared fina, con dos cálculos calcificados de hasta 13 mm. Cambios degenerativos multisegmentarios de la columna dorsolumbar. No se observa lesiones óseas traumáticas ni destructivas. Gruesa calcificación mamaria derecha.

IMPRESIÓN DIAGNÓSTICA:
Signos de mediastinitis descendente, según lo descrito, con pequeño bolsillo de líquido paracardíaco posterior derecho. Ateromatosis aortocoronaria y de troncos supraaórticos. Nódulo tiroideo izquierdo. Los hallazgos descritos en relación al riñón izquierdo impresionan estar en contexto inflamatorio - infeccioso. Colecistolitiasis.